Informe de TC de tórax

Hallazgos:
Tubo endotraqueal con extremo inferior a 21 mm de la carina. Leve a moderado derrame pleural bilateral, simétrico, sin signos de tabicación asociado a atelectasia pasiva en los lóbulos inferiores. Engrosamientos pleurales en forma de placas más evidentes en tercio superiores. Corazón de tamaño normal. Derrame pericárdico laminar. Calcificaciones parietales de arterias coronarias. La aorta torácica es de calibre normal, mide 28 y 26 mm en sus porciones ascendente y descendente respectivamente. No se observan signos de disección ni hematomas murales. Presenta calcificaciones parietales en sus porciones descendente y arco aórtico, Placa parcialmente calcificada proximal en la arteria subclavia izquierda con estenosis entre 50- 70%. El tronco de la arteria pulmonar mide 24 mm. No se observa linfonodos mediastínicos aumentados de tamaño. Catéter venoso central izquierdo con extremo distal a nivel de la rama derecha de la arteria pulmonar. Se observan dos tubo de drenaje a nivel de mediastino anterior con extremos distales a nivel del espacio retroesternal y espacio pre-vascular. Se observa un tercer tubo de drenaje a nivel del tercio superior del hemitórax izquierdo. No se observan colecciones ni cambios inflamatorios en relación al trayecto de los tubos de drenaje. Cambios quirúrgicos en el mediastino y región esternal. Neumotórax izquierdo laminar.

Impresión:
Examen sin evidencias de dilataciones aneurismáticas ni disección aórtica. Cambios post cirugía de revascularización miocárdica. Derrame pleural bilateral, asociado a atelectasia pasiva de segmentos basales de lóbulos inferiores. Derrame pericárdico laminar. Estenosis significativa de la arteria subclavia izquierda proximal. Ateromatosis aorto coronaria.